Descripción de hallazgos: Árbol tráqueo-bronquial principal permeable. Grandes vasos mediastínicos de trayecto y calibre normal. Pulmones bien insuflados, sin imágenes de condensación. Nódulos pulmonares segmento basal lateral de 7 mm, y anteromedial de 5 mm del lóbulo inferior izquierdo, paracisural izquierdo de 4 mm, sin cambios con respecto a examen previo. No se evidencian nuevas lesiones. Enfisema paraseptal en lóbulos superiores. No se observa derrame pleural. No se observa linfonodos mediastínicos aumentados de tamaño. Corazón de tamaño normal.
Impresión: Control de nódulos pulmonares sin cambios significativos desde 2010. Enfisema pulmonar.